TC de tórax

Descripción de hallazgos:
Aorta torácica de calibre normal en todos los segmentos. Medidas de la aorta (en mm): plano valvular 23 x 26, unión sinotubular, región sinusal 30 x 31 x 33, unión sinotubular 30 x 31, aorta ascendente 37 x 34, arco 34 x 35, istmo 32 x 31, aorta descendente 31 x 32. No se observa flap de disección ni hematoma parietal, tampoco cambios inflamatorios periaórticos. Placas de ateroma parietales predominantemente no calcificadas en el arco aórtico y aorta descendente, de superficie levemente irregular, que se extienden al origen de los troncos supraaórticos, los que se encuentran permeables, sin áreas de estenosis significativas. El origen de las arterias coronarias es normal, presentan algunas calcificaciones. Corazón de tamaño normal. No se observa derrame pericárdico. No se identificó derrame pleural. Hernias diafragmáticas posteriores bilaterales con contenido adiposo. Calcificación en la pleura diafragmática derecha de 10 mm. Adenopatías hiliares de 12 mm a derecha y de 11 mm a izquierda calcificadas. También hay algunos linfonodos de menor tamaño calcificados en el mediastino. Tronco arterial pulmonar de calibre normal. Pequeña hernia hiatal por deslizamiento. Vía aérea principal permeable. Algunos tapones mucosos en la vía aérea distal del segmento posterior del lóbulo superior derecho, con leve dilatación bronquiolar y algunos nodulillos peribronquiolares. En este mismo segmento se observa un nódulo sólido de 9 mm (129). Trazas de enfisema centroacinar. Sin lesiones óseas de carácter agresivo.

Impresión diagnóstica:
Ateromatosis aortocoronaria. Nódulo pulmonar del lóbulo superior derecho, de naturaleza indeterminada. Adenopatías hiliares calcificadas. Hernia hiatal.